Hallazgos: Vía aérea principal permeable, con algunas secreciones en el lumen de la tráquea, y fenómenos de impactación mucosa en la vía aérea periferica Engrosamiento bilateral de las paredes bronquiales. Leve enfisema paraseptal bilateral. Pequeños focos de condensación periféricos y atelectasias subsegmentarias en los lóbulos inferiores. Algunos nódulos pulmonares bilaterales menores de 6 mm., varios de ellos calcificados. No se observa derrame pleural. Grandes vasos mediastínicos de calibre conservado, con algunas placas de ateroma calcificadas parietales aórticas y en troncos supraaórticos. Corazón levemente aumentado de tamaño, con una dilatación focal de la pared libre del ventrículo derecho. Algunos linfonodos mediastínicos paratraqueales superiores e inferiores bilaterales, y sub-aórticos menores de 10 mm. Dispositivo marcapaso en pared torácica anterior izquierda con electrodos con extremos en aurícula derecha, ventrículo derecho y rama tributaria del seno coronario. Pequeña hernia hiatal por deslizamiento. Leve cantidad de líquido peritoneal y algunas burbujas de gas compatible con antecedentes de peritoneo diálisis.
Impresión: Sin evidencias de fibrosis pulmonar. Pequeños focos de condensación y atelectasia parcial de los lóbulos inferiores. Signos de enfermedad de la vía aérea. Ateromatosis cálcica aórtica y de tronco supraaórticos. Cardiomegalia leve. Pequeños nódulos pulmonares bilaterales de naturaleza indeterminada.